Tomografía computada de tórax

Hallazgos:
Árbol traqueo- bronquial principal permeable. No se observan imágenes de condensación. Nódulos pulmonares de 3 mm, uno en segmento posterior del lóbulo inferior izquierdo (imagen 168), otro en el lóbulo superior izquierdo (imagen 69) y otro en el lóbulo medio (imagen 105), todos ellos sin cambios respecto estudio previo. Persiste pequeña opacidad en vidrio esmerilado mal definida de 6 mm (imagen 168), adyacente a nódulo en segmento posterior del lóbulo inferior izquierdo (imagen 167). Nódulo subpleural de 6 mm en el segmento posterior del LII con aspecto de un linfonodo (imagen 220). Superficies pleurales y pericardio sin alteraciones. Corazón de tamaño normal. Grandes vasos mediastínicos de trayecto y calibre normal. No se observa linfonodos mediastínicos aumentados de tamaño. Esqueleto torácico sin lesiones infiltrativas.

Impresión:
Nódulos pulmonares bilaterales y opacidad en vidrio esmerilado de naturaleza indeterminada, sin cambios respecto estudio previo.